TC de tórax

Descripción de hallazgos:
Tráquea y bronquios permeables, de calibre normal. Pulmones bien insuflados. No se observan focos de condensación ni nódulos. Superficies pleurales normales. Grandes vasos de trayecto y calibre conservado. Corazón de tamaño normal. Pericardio sin alteraciones. Linfonodos hiliares y mediastínicos normales.

Impresión diagnóstica:
Examen sin hallazgos sugerentes de diseminación secundaria intratorácica.